Descripción de hallazgos: Árbol traqueo-bronquial principal permeable. Persisten sin cambios las imágenes parenquimatosas compatibles con atelectasias redondas en el segmento anterior del lóbulo superior derecho y de ambos lóbulos inferiores, en relación a placas pleurales parcialmente calcificadas en la pared anterior derecha, posterior bilateral y en ambas superficies diafragmáticas, las cuales presentan similar tamaño y características. Nódulos sólidos no calcificados de 3 mm en segmentos basales posterior y basal anterior del lóbulo inferior derecho y un nódulo sólido de 6 mm en el segmento anterior del lóbulo superior izquierdo, todos sin cambios. Grandes vasos mediastínicos de calibre conservado. Placas de ateroma calcificadas aórto-coronarias y de vasos supraaórticos. Persiste un engrosamiento parietal de aorta ascendente visible en estudios anteriores. Como variante anatómica se observa un tronco venoso braquiocefálico izquierdo que se une al tronco braquiocefálico derecho normalmente por sobre y además bajo el arco aórtico. Corazón de tamaño conservado. Pericardio sin alteraciones. Colelitiasis como hallazgo incidental.
Impresión: Control de enfermedad pleural por asbesto con atelectasias redondas sin variaciones. Pequeños nódulos pulmonares bilaterales estables.